Tomografía computada de tórax

Descripción de hallazgos:
Árbol tráqueo-bronquial principal permeable. Grandes vasos mediastínicos de configuración habitual. Arteria pulmonar de calibre en límite superior, mide 33 mm a nivel de su tronco principal. Pulmones hipoinsuflados con opacidades en vidrio esmerilado bilaterales, asociado a engrosamiento intersticial peribroncovascular axial y de los planos cisurales. Focos de relleno alveloar confluente en el lóbulo superior izquierdo. Atelectasias bibasales y derrame pleural bilateral de gran cuantía. Adenopatías mediastínicas paratraqueales, para aorticas y prevasculares, de hasta 15mm. Corazón de tamaño normal aumentado de tamaño en forma global, sin signos de derrame pericardico

Impresión:
Los hallazgos pueden estar en contexto de un cuadro de edema pulmonar y focos neumonicos asociados.